Descripción de hallazgos: El pequeño nódulo del segmento anterior del lóbulo superior derecho no presenta variaciones. Los numerosos nódulos en relación a los planos cisurales a derecha no presentan variaciones significativas, salvo uno en el segmento superior del lóbulo inferior derecho que mide aproximadamente 6 mm de diámetro, y que en examen previo era casi imperceptible. En el segmento basal anteromedial del lóbulo inferior izquierdo ha aparecido un nódulo paracisural de 6 mm de diámetro. El árbol traqueobronquial principal se observa permeable. No se observa linfonodos mediastínicos aumentados de tamaño. Cámaras cardíacas de tamaño normal. No se observa derrame pleural.
Impresión diagnóstica: Discreto aumento de tamaño de dos nódulos pulmonares. Resto sin variaciones.